Descripción de hallazgos:
Árbol tráqueo-bronquial principal permeable. Grandes vasos mediastínicos de trayecto y calibre normal. Pulmones bien insuflados, sin imágenes de condensación. Nódulo sólido de 5 mm en el segmento basal anteromedial del LII. No se observa derrame pleural. No se observa linfonodos mediastínicos aumentados de tamaño. Corazón de tamaño normal. Válvula aortica protésica. Cambios posquirúrgicos de cirugía de revascularización miocárdica. Numerosos nódulos hepáticos hipodensos compatibles con quistes. Pequeña hernia hiatal. Suturas metálicas de esternotomía, bien posicionadas.

Impresión diagnóstica:
Nódulo pulmonar izquierdo de naturaleza indeterminada. Pequeña hernia hiatal.